TC de tórax
Hallazgos: En el lóbulo medio se identifica una lesión densa, redondeada, periférica, de aproximadamente 4,4 cm en el eje mayor, hacia la cual se incurvan las estructuras broncovasculares. En el segmento superior del lóbulo inferior derecho se observa una imagen densa, periférica, de similares características a la lesión antes mencionada, pero de menor tamaño. También se incurvan hacia ellas estructuras broncovasculares. En el parénquima adyacente se observa algunas bandas parenquimatosas que se dirigen en forma perpendicular a la superficie pleural, todo esto asociado a placas de engrosamiento pleural difusas. Enfisema centrolobulillar de moderada cuantía. Aumento de tamaño del ventrículo izquierdo. Electrodos marcapasos.
Impresión: La imagen descrita en el lóbulo medio y en el segmento superior del lóbulo superior derecho tienen características compatibles con atelectasias redondas. El aumento de grosor de la pleura y las bandas parenquimatosas perpendiculares en la superficie pleural, posiblemente corresponden a cambios secundarios a exposición a asbesto. Enfisema centrolobulillar.